Tomografía computada de tórax

Descripción de hallazgos:
Árbol traqueo-bronquial principal permeable. Pulmones adecuadamente insuflados, sin imágenes de condensación ni nódulos. Trazas de enfisema, inclusive un foco de enfisema centrolobulillar en segmento basal medial del LID de 12mm. Superficies pleurales y pericardio sin alteraciones. Corazón de tamaño normal. Grandes vasos mediastínicos de trayecto y calibre normales. El tronco de la arteria pulmonar mide 27 mm. No se observan linfonodos mediastínicos aumentados de tamaño. Esqueleto torácico sin lesiones de aspecto agresivo. La imagen de abdomen superior se observa disminución difusa de la atenuación del hígado.

Impresión:
Mínimo enfisema pulmonar. Esteatosis hepática.